Tomografía computada de tórax
Hallazgos: Tráquea y bronquios principales permeables. No se observan nódulos pulmonares sospechosos. Pequeño nódulo pulmonar sólido de 3 mm en el segmento basal lateral del lóbulo inferior izquierdo (Imagen 227), sin cambios. Superficie pleural y pericárdica sin alteraciones. No se aprecian linfonodos mediastínicos aumentado de tamaño. Esqueleto torácico sin evidencia de lesiones agresivas. Se ha instalado un catéter reservorio para quimioterapia en región pectoral derecha, con extremo distal en vena cava superior. Resto sin variaciones significativas.
Impresión: Nodulo pulmonar basal izquierdo de aspecto indeterminado, sin variaciones con respecto a estudio previo.